Tomografía computada de tórax
Hallazgos: Árbol traqueo bronquial principal permeable. Pulmones adecuadamente insuflados. leve enfisema centrolobulillar homogéneo. Nódulo en vidrio esmerilado de 4 mm en lóbulo superior izquierdo (imagen 46). Corazón de tamaño normal. Grandes vasos mediastínicos de trayecto y calibre normales. No se observan linfonodos mediastínicos aumentados de tamaño. Tiroides sin alteraciones. Esqueleto torácico sin lesiones traumáticas ni filtrativas evidentes.
Impresión: Nódulo pulmonar sub sólido, indeterminado. Leve enfisema.